Informe de TC de tórax

Antecedentes clínicos:
Síndrome febril sin foco, cirrosis hepática.

Hallazgos:
Tráquea y bronquios fuentes permeables. Severo derrame pleural derecho, con densidad de agua, de contornos algo convexos en el lóbulo superior, sin engrosamiento ni realce de las hojas pleurales. Moderado derrame pleural izquierdo. Atelectasia completa del lóbulo inferior derecho y parcial del lóbulo medio. No se observa nódulos pulmonares sospechosos. No se observa neumotórax. La vena yugular interna derecha es pequeña. Restantes grandes vasos del mediastino permeables y de calibre conservado. Corazón de tamaño normal. No se observa derrame pericárdico. Linfonodos mediastínicos de tamaño normal. Catéter central derecho con extremo distal en aurícula derecha. Sonda enteral avanzada a abdomen. Esqueleto torácico sin lesiones destructivas.

Impresión diagnóstica:
Severo derrame pleural derecho con incipientes signos de loculación y moderado derrame pleural izquierdo. Atelectasia lobar inferior derecha y del lóbulo medio. Signos de trombosis venosa crónica yugular interna derecha.